Hallazgos:
Árbol traqueo-bronquial principal permeable. Opacidades reticulares de predominio periférico, que comprometen todos los lóbulos pulmonares, con gradiente ápico basal, asociado a bronquiectasias por tracción y áreas de panal en recesos costofrénicos de forma bilateral. Leve enfisema pulmonar. No se observan focos de condensación. Superficies pleurales y pericardio sin alteraciones. Dilatación de aorta ascendente, que mide hasta 42 mm. Ateromatosis aórtica y coronaria Dilatación del tronco de la arteria pulmonar, mide 32 mm. Corazón de tamaño normal. Calcificaciones en la válvula aórtica. Leve engrosamiento del pericardio, sin calcificaciones No se observan linfonodos mediastínicos mayores de 10 mm. No se identifica lesiones óseas de aspecto agresivo. fractura por aplastamiento de T9. Barras de estabilización de columna lumbar. Dilatación esofágica en toda su extensión.

Impresión diagnóstica:
Examen negativo para neumonía por COVID-19. Enfermedad pulmonar intersticial difusa con elementos de fibrosis, con patrón compatible con UIP. Dilatación del tronco de la arteria pulmonar, que puede estar en contexto de hipertensión pulmonar. Dilatación esofágica Leve dilatación de la aorta ascendente.